Hallazgos: Neoplasia rectal, Obs cáncer de recto. Hallazgos. Vía aérea principal permeable. No se observa focos de condensación ni nódulos pulmonares mayores de 4 mm. Pequeña imagen nodular de 2 mm en segmento apical del lóbulo superior derecho (imagen 39), que pudiera corresponder a intersección de estructuras vasculares. Pequeños nódulos calcificados subpleurales en el lóbulo inferior derecho, benignos. No se observa derrame pleural. Grandes vasos mediastínicos de calibre normal. Corazón de tamaño normal. No se observa derrame pericárdico. Presencia de abundante tejido tímico en mediastino anterior, sin nódulos. No se observa linfonodos mediastínicos aumentados de tamaño. Esqueleto torácico sin lesiones destructivas.
Impresión: Sin evidencias de diseminación secundaria.